Informe de TC de tórax

Hallazgos:
Árbol tráqueo-bronquial principal permeable. No se observan imágenes de condensación Bandas atelectásicas en los lóbulos inferiores. Enfisema paraseptal y centrolobulillar mayor a derecha. No se observa derrame pleural ni neumotórax. Grandes vasos mediastínicos de trayecto y calibre normales. Corazón de tamaño normal. No se observa linfonodos mediastínicos aumentados de tamaño. Sonda enteral con extremo infradiafragmático.

Impresión diagnóstica:
Enfisema pulmonar.